INFORME DE TC DE TÓRAX
DESCRIPCIÓN DE HALLAZGOS: Árbol tráqueo-bronquial principal permeable. Grandes vasos mediastínicos de trayecto y calibre normal. Pulmones bien insuflados, sin imágenes de condensación. En el pulmón izquierdo se observan dos nódulos en el lóbulo superior y dos en el inferior de 4 y 5 mm. y algunas opacidades nodulares mal definidas. Opacidades de aspecto hipoventilatorio basal bilateral. No se observa derrame pleural. No se observa linfonodos mediastínicos aumentados de tamaño. Corazón de tamaño normal.
IMPRESIÓN: Pequeños nódulos pulmonares izquierdos de naturaleza indeterminada.